TC de tórax

Hallazgos:
En el parénquima persisten los múltiples pequeños nódulos pulmonares distribuidos principalmente en ambos lóbulos superiores de distribución peri-linfática, asociados a adenopatías mediastínicas e hiliares bilaterales, que dado los antecedentes es compatible con neumoconiosis. No han aparecido otros nódulos. Nódulo descrito en el segmento superior del lóbulo inferior que medía 13 mm. no presenta cambios de tamaño ni morfología. No se observa derrame pleural. Grandes vasos de trayecto y calibre conservado. Corazón de tamaño normal.

Impresión:
Nódulos pulmonares bilaterales sin cambios al comparar con estudios previos. Hallazgos compatibles con silicosis.